Informe de TC de tórax
Descripción de hallazgos: Árbol traqueo bronquial principal permeable. No se observan focos de condensación. En la región central del lóbulo medio, se observa al menos cuatro nódulos sólidos de contornos irregulares, con imágenes de broncograma aéreo, los que miden entre 4 y 13 mm de diámetro, algunos con tendencia a agruparse. No se observa derrame pleural ni neumotórax. Grandes vasos mediastínicos de trayecto y calibre normales. Corazón de tamaño normal. No se observa derrame pericárdico. Calcificaciones en arterias coronarias. Numerosas linfonodos supraclaviculares, paratraqueales superiores e inferiores bilaterales, prevasculares, paracardiacos, subcarinales, retrocrurales e hiliares de hasta 31 mm en la región subcarinal. Lesiones mixtas múltiples en cuerpos vertebrales dorsales y primer cuerpo vertebral lumbar.
Impresión: Adenopatías mediastínicas, supraclaviculares e hiliares bilaterales que pueden estar en contexto de un trastorno linfoproliferativo. Nódulos pulmonares sólidos en el lóbulo medio de naturaleza indeterminada, que pudieran ser manifestación de su patología de base. Lesiones mixtas en columna dorsal y lumbar con aspecto de implantes secundarios.